Descripción de hallazgos:
Control CA renal. Hallazgos. Tráquea y bronquios principales permeables. Estructuras vasculares mediastínicas de trayecto y calibre normales. No se observa linfonodos mediastínicos aumentados de tamaño. No se identifican nódulos pulmonares. Corazón de tamaño normal. Pericardio fino. Superficie pleural lisa. Ginecomastia.

Impresión diagnóstica:
Sin evidencia de diseminación intratorácica de su enfermedad de base..